Tomografía computada de tórax

Descripción de hallazgos:
En el segmento apical del lóbulo superior derecho se observa un pequeño foco de densidad con atenuación en vidrio esmerilado. No se observa masas ni nódulos pulmonares. Escasas imágenes de enfisema paraseptal en los lóbulos superiores. El árbol traqueo bronquial principal se observa permeable. Las estructuras vasculares mediastínicas no presentan alteraciones. Cámaras cardíacas de tamaño normal. No se observa derrame pericárdico. No se observa derrame pleural. Linfonodos mediastínicos de tamaño dentro de rangos normales.

Impresión:
compatible con una zona de ocupación del espacio alveolar por sangre. Enfisema pulmonar leve.